Informe de TC de tórax

Hallazgos:
Árbol traqueo bronquial principal permeable. No se observan focos de condensación. Nódulos pulmonares bilaterales, no presentan cambios en número ni tamaño. No se observan las opacidades reticulares y en vidrio esmerilado de lóbulo medio descritas en examen previo. Mínimo enfisema paraseptal apical derecho. No se observa derrame pleural. Grandes vasos mediastínicos de trayecto y calibre normales. El tronco de la arteria pulmonar mide 23 mm y la aorta ascendente 30 mm y la aorta descendente 25 mm. Defectos de llene en rama segmentaria y ramas subsegmentarias basal anteromedial y subsegmentarias basales laterales del lóbulo inferior izquierdo, sugerentes con trombos, en este estudio no angiográfico. Dudosos defectos de llene en el lóbulo inferior derecho. Placas de ateroma hipodensas en aorta descendente y troncos supraaórticos, con pequeñas ulceraciones en la superficie de las placas. Corazón de tamaño normal. No se observa derrame pericárdico. No se observa linfonodos mediastínicos aumentados de tamaño. Linfonodo hiliar izquierdo de 7 mm. No se observan lesiones óseas destructivas del esqueleto torácico. Reservorio en pared torácica anterior izquierda con catéter con extremo en vena cava superior. Pequeño nódulo hipodenso tiroideo derecho de 3 mm.

Impresión:
Nódulos pulmonares bilaterales de naturaleza indeterminada sin cambios, respecto a examen previo. Signos de tromboembolismo pulmonar segmentario y subsegmentario izquierdo. Ateromatosis de la aorta descendente y troncos supraaórticos. Mínimo enfisema pulmonar.